TC de tórax

Descripción de hallazgos:
Árbol traqueobronquial principal permeable. No se observan imágenes de condensación ni nódulos sospechosos. Escaso retículo en las porciones posteriores del LID, de aspecto hipoventilatorio. Atelectasias subsegmentarias basales derechas. Superficies pleurales y pericardio sin alteraciones. Corazón de tamaño normal. Grandes vasos mediastínicos de calibre y trayecto normales. Ateromatosis cálcica aórtica y de vasos supra-aórticos. Linfonodos mediastínicos de tamaño normal. No se observan lesiones óseas traumáticas ni destructivas en el esqueleto toráxico.

Impresión:
Ateromatosis cálcica aórtica y de vasos supra-aórticos.